Tomografía computada de tórax
Hallazgos: Árbol tráqueo-bronquial principal permeable. Focos de condensación en la língula, LM y en ambos lóbulos inferiores, de mayor tamaño a izquierda. En el espesor del foco de condensación del LII, Nódulos centrolobulillares con aspecto de árbol en brote en el LSD y en el LM. Nódulo sólido de 6 mm en el segmento superior del LID. Adyacente a este hallazgos se observa un nódulo adosado a la pleura. Leve derrame pleural izquierdo. Grandes vasos mediastínicos de trayecto y calibre normal. No se observa linfonodos mediastínicos aumentados de tamaño. Corazón de tamaño normal. Imagen de gas extraluminal en el abdomen superior.
Impresión: Múltiples focos de condensación bilaterales y signos de bronquiolitis infecciosa en el LSD y LM, y en el LII. Leve derrame pleural izquierdo. Imagen de neumoperitoneo en el abdomen superior, se sugiere estudio dirigido.